Hallazgos: Tráquea y bronquios principales permeables. Atelectasia parcial de lóbulos inferiores y lóbulo superior izquierdo. No se observa nódulos sospechosos. Derrame pleural moderado bilateral mayor a izquierda, de aspecto loculado a derecha. Corazón de tamaño normal. Pericardio sin alteraciones. Marcapasos en hemitórax izquierdo, cable continuo, con electrodo epicárdico en ventrículo derecho. Trombosis venosa izquierda braquial proximal, axilar, subclavia y braquiocefálica, con trombo insinuado en vena cava superior. Calcificaciones en el lumen de venas subclavia izquierda y tronco braquiocefálico izquierdo. Vena yugular interna izquierda y venas yugular interna, subclavia, axilar y segmentos visibles de la braquial a derecha permeables y de calibre conservado. Restantes vasos mediastínicos de trayecto y calibre normal. Ateromatosis calcificada aórtica y de arteria subclavia derecha. No se observa linfonodos mediastínicos mayores de 10 mm. Esqueleto torácico sin lesiones traumáticas ni destructivas. Enfisema de partes blandas en pared lateral superior izquierda del tórax, de menor magnitud. Aumento de densidad del tejido adiposo subcutáneo de la pared torácica a izquierda compatible con edema. Nódulo tiroideo izquierdo, sin cambios. Colección líquida de aproximadamente 54 x 7 mm en el espesor del músculo pectoral mayor izquierdo. Signos de mastectomía derecha.
Impresión: Extensa trombosis venosa que se extiende desde vena braquial proximal izquierda hasta tronco braquicefálico ipsilateral, insinuándose en vena cava superior. Derrame pleural bilateral moderado, a derecha con signos de loculación. Ateromatosis aórtica. Colección líquida laminar pectoral mayor izquierda, posiblemente residual post procedimiento. Resto sin cambios significativos.